Informe de TC de tórax

Hallazgos:
Árbol tráqueo-bronquial principal permeable. Grandes vasos mediastínicos de trayecto y calibre normal. Pulmones bien insuflados. En ambos campos pulmonares se observan opacidades en vidrio esmerilado, asociado a zonas de atrapamiento aéreo e imágenes en mosaico que se hacen más evidentes en los cortes espirativos. No se observa panalización. En el segmento anterior del LSD se identifican 2 nódulos de 7 mm y 3 mm de diámetro respectivamente Nódulo subpleural de 3,8 mm de base ubicado en segmento apicoposterior. Bandas atelectásicas subsegmentarias basales bilaterales y apicales bilaterales. No se observa derrame pleural. No se observa linfonodos mediastínicos aumentados de tamaño. Corazón de tamaño normal.

Impresión:
Los hallazgos descritos son compatibles con enfermedad de la vía aérea pequeña (bronquiolitis constrictiva) Nódulos pulmonares de naturaleza indeterminada.